Informe de TC de tórax

Hallazgos:
No se observan defectos de llene en el árbol arterial pulmonar compatibles con trombos. Tronco de la arteria pulmonar de 23 mm de diámetro. Cámaras cardiacas de tamaño conservado, con relación VD/VI < 1. Grandes vasos mediastínicos sin alteraciones. No se observan linfonodos mediastínicos aumentados de tamaño. Superficies pleurales y pericardio sin alteraciones. Árbol traqueo-bronquial principal permeable. No se observan imágenes de condensación ni nódulos mayores a 4mm. Atelectasias subsegmentarias basales bilaterales. Esqueleto torácico sin lesiones traumáticas ni infiltrativas evidentes.

Impresión:
Examen sin evidencias de tromboembolismo pulmonar. Atelectasias subsegmentarias basales bilaterales.